TOMOGRAFÍA COMPUTADA DE TÓRAX

HALLAZGOS:
Árbol traqueo-bronquial principal permeable. Pequeña banda atelectásica en el segmento basal posterior izquierdo. Pequeño nodulo solido periférico de 3 mm en el lobulo superior izquierdo (imagen 38). Nódulo de 3 mm con centro radiolucido en el LII (imagen 102). Superficies pleurales y pericardio sin alteraciones. Corazón de tamaño normal. Ateromatosis aortica. Grandes vasos mediastínicos de trayecto y calibre normales. No se observan linfonodos mediastínicos aumentados de tamaño. Espondilosis multisegmentaria. Sin lesiones traumáticas ni infiltrativas evidentes.

IMPRESIÓN DIAGNÓSTICA:
Pequeños nódulos pulmonares de naturaleza indeterminada. Ateromatosis aórtica.